Informe de TC de tórax

Descripción de hallazgos:
Examen técnicamente adecuado, con buena opacificación de la arteria pulmonar y sus ramas. No se observan defectos de llene en el árbol arterial pulmonar compatibles con trombos. Tronco de la arteria pulmonar de 20 mm de diámetro. Cámaras cardiacas de tamaño conservado, con relación VD/VI < 1. Grandes vasos mediastínicos sin alteraciones. No se observan linfonodos mediastínicos aumentados de tamaño. Derrame pleural bilateral de mayor cuantía a derecha, asociado a atelectasia a del lóbulo inferior derecho Árbol traqueo-bronquial principal permeable. Se observan múltiples nódulos y masas pulmonares bilaterales, las de mayor tamaño a derecha de 70 x 48 en el LID, de 46 x 41 en el segmento anterior del LSD con base mediastínica y a izquierda en el segmento anterior del LSD de 43 x 32 mm. Patrón en vidrio esmerilado, asociada nódulos centrolobulillares y áreas de relleno alveolar del segmento anterior del LSD. Masa de partes blandas del cuerpo esternal en su porción inferior asociado a rasgo de fractura transversa, parcialmente desplazada. Fractura por aplastamiento de bordes redondeados del cuerpo vertebral del D4, sugerente de origen secundario. Lesiones osteolíticas de aspecto secundario de los cuerpos vertebrales D11 y D12. Hígado aumentado de tamaño, con múltiples lesiones hipodensas con pequeñas calcificaciones en su interior sugerentes de compromiso secundario.

Impresión:
Examen sin evidencia de tromboembolismo pulmonar. Masas y nódulos pulmonares bilaterales de aspecto secundario. Patrón en vidrio esmerilado, nódulos centrolobulillares y áreas de relleno alveolar del segmento anterior del LSD. Considerar compromiso inflamatorio infeccioso. Derrame pleural bilateral mayor a derecha asociado a atelectasia a del LID. Fractura en hueso patológico del cuerpo esternal y cuerpo vertebral D4. Lesiones osteolíticas de aspecto secundario de los cuerpos vertebrales de D2, D11 y D12 Lesiones focales hepáticas múltiples, de aspecto secundario.